Informe de TC de tórax
Descripción de hallazgos: Examen técnicamente adecuado, con buena opacificación de la arteria pulmonar y sus ramas. No se observan defectos de llene en el árbol arterial pulmonar compatibles con trombos. Tronco de la arteria pulmonar de 19 mm de diámetro. Cámaras cardiacas de tamaño conservado, con relación VD/VI < 1. Aorta de trayecto calibre normal con placas de ateroma mixtas en su porción descendente y arco aórtico, así como en el origen de los troncos supraaórticos. Como variante anatómica de arteria subclavia izquierda y ambas arterias carótidas comunes tiene como origen un tronco común. No se observan linfonodos mediastínicos aumentados de tamaño. Superficies pleurales y pericardio sin alteraciones. Árbol traqueo-bronquial principal permeable. No se observa imágenes de condensación ni nódulos sospechosos. Leve enfisema centroacinar. Esqueleto torácico sin lesiones destructivas. Incidentalmente se identifica parcialmente lesión hipodensa en la pelvis renal izquierda, no caracterizable este estudio.
Impresión: Examen sin evidencias de tromboembolismo pulmonar. Leve enfisema pulmonar. Ateromatosis aortocoronaria y de troncos supraaórticos. Lesión hipodensa en la pelvis renal izquierda, parcialmente caracterizable en este estudio.